TC DE TÓRAX

HALLAZGOS:
Árbol traqueo-bronquial principal permeable. Pulmones bien insuflados, no se observan focos de condensación ni nódulos. Bulas subpleurales apicales bilaterales de 30 mm a derecha y 21 mm a izquierda. Superficies pleurales y pericardio sin alteraciones. Aorta toracica de calibre normal. Permeable. No se observan flaps de disección. Arteria pulmonar de calibre normal. Adenopatía axilar izquierda de 2 cm. Linfonodos mediastínicos de tamaño normal. Corazón aumentado de tamaño. Esqueleto torácico sin lesiones.

IMPRESIÓN:
Bulas subpleurales apicales bilaterales. Adenopatías axilar izquierda de naturaleza indeterminada. Cardiomegalia.